Tomografía computada de tórax

Hallazgos:
Se logra adecuado contraste a nivel de arteria pulmonar y ramas segmentarias. No se observan defectos de llene sugerentes de trombos. Arteria pulmonar a nivel de la bifurcación aumentada de calibre, mide 36 cms.. Cámaras cardiacas aumentadas de tamaño, con relación VD/VI mayor a 1 y reflujo del medio de contraste a venas hepáticas. Árbol tráqueo-bronquial principal permeable. Grandes vasos mediastínicos de trayecto y calibre normal. Ateromatosis aórtica cálcica. No se observa dilatación de arterias bronquiales. Pulmones bien insuflados, sin imágenes de condensación ni nódulos. Bronquiectasias aisladas en el segmento lateral del lóbulo medio. No se observa derrame pleural ni pericárdico. No se observa linfonodos mediastínicos aumentados de tamaño.

Impresión:
Examen sin evidencias para tromboembolismo pulmonar. Signos de hipertensión pulmonar. Bronquiectasias aisladas en el segmento lateral del lóbulo medio. Cardiomegalia. Ateromatosis aórtica cálcica.